Informe de TC de tórax
Descripción de hallazgos: Examen técnicamente adecuado, con buena opacificación de la arteria pulmonar y sus ramas. No se observan defectos de llene en el árbol arterial pulmonar compatibles con trombos. Tronco de la arteria pulmonar de 30 mm de diámetro. Cámaras cardiacas de tamaño conservado, con relación VD/VI < 1. Ateromatosis cálcica del arco aórtico. Adenopatías paratraqueales bilaterales, prevasculares, subcarinales, paraaórticas y paraesofágicas de hasta 17 mm. Superficies pleurales y pericardio sin alteraciones. Árbol traqueo-bronquial principal permeable. Bronquiectasias y bronquiolectasias por tracción, de predominio en lóbulos inferiores. Pulmones adecuadamente insuflados. Persistencia de las opacidades en vidrio esmerilado, persistiendo algunas áreas multifocales parcheadas asociadas a engrosamiento septal con apariencia en empedrado y otras subpleurales bibasales. Ya no se observan focos de condensación. Acuñamiento del cuerpo vertebral de T12.
Impresión: Examen sin evidencias de tromboembolismo pulmonar. Persistencia de las opacidades en vidrio esmerilado bilaterales, con desaparición de los focos de condensación vistos en estudio previo. Hallazgos compatibles con neumonia por COVID 19.